TOMOGRAFÍA COMPUTADA DE TÓRAX

HALLAZGOS:
Árbol tráqueo-bronquial principal permeable. Bronquiectasias en las regiones mediales de ambos lóbulos inferiores, de similar distribución respecto a estudio previo. Se observa una imagen de condensación a nivel basal posterior del lóbulo inferior derecho y del segmento ántero-medial del lóbulo inferior izquierdo, este último, de bordes irregulares y en estrecho contacto con la cisura mayor y un bronquio segmentario. Tenues imágenes nodulares centro-lobulillares y patrón de árbol en brote, en ambos lóbulos inferiores. Adenopatía subaórtica de 10 mm y linfonodos hiliares a izquierda de hasta 10 mm, sin cambios significativos respecto a estudio previo. Principales vasos mediastínicos de trayecto y calibre conservado. Ateromatosis cálcica del arco aórtico y troncos supraaórticos. Dilatación de arterias bronquiales. Derrame pleural izquierdo, laminar. No se observa derrame pericárdico. Corazón de tamaño normal. Esqueleto torácico sin lesiones traumáticas ni infiltrativas evidentes. Tiroides de tamaño aumentado, ya descrito en examen previo. Quistes simples renales bilaterales.

IMPRESIÓN:
Focos de condensación bilaterales, que puede corresponder a origen inflamatorio-infeccioso. Se sugiere control del foco de condensación izquierdo en 6- 8 semanas. Bronquiectasias bilaterales, de similar distribución respecto a estudio previo. Dilatación de arterias bronquiales. Adenopatías de mediastínicas e hiliar izquierda, sin cambios significativos respecto estudio previo. Ateromatosis de la aorta y vasos supraaórticos. Bocio difuso que se sugiere estudiar dirigidamente.